Hallazgos: Árbol traqueo-bronquial principal permeable. Dos pequeños nódulos pulmonares calcificados de aspecto benigno en segmento superior de ambos lóbulos inferiores. Banda atelectásica lingular inferior. Densidades irregulares periféricas en el lóbulo superior derecho, compatible con secuelas de neumonitis actínica Linfonodos hiliares bilaterales con calcificaciones. Superficies pleurales y pericardio sin alteraciones. Corazón de tamaño normal. Grandes vasos mediastínicos de trayecto y calibre normales, aorta torácica con calcificaciones parietales. No se observan linfonodos mediastínicos aumentados de tamaño. Esqueleto torácico sin lesiones.
Impresión: Pequeños nódulos pulmonares de aspecto benigno. Ateromatosis aortica. Cambios post actínicos en el lobulo superior derecho.